INFORME DE TC DE TÓRAX
HALLAZGOS: Vía aérea principal permeable. No se observa focos de condensación ni nódulos pulmonares. Opacidades en vidrio esmerilado en las regiones mediales de los lóbulos inferiores, que persisten en adquisición en prono, sin bronquiolectasias por tracción ni panalización. No se observa derrame pleural. Grandes vasos mediastínicos de calibre normal, arteria subclavia derecha aberrante como variante anatómica. Calcificaciones parietales aórticas. Corazón con dilatación de la aurícula izquierda. No se observa derrame pericárdico. No se identificaron adenopatías. Sin lesiones óseas de carácter agresivo. Secuelas de fracturas costales anteriores a derecha. Lesión erosiva de bordes escleróticos de aspecto no agresivo en la plataforma superior del cuerpo vertebral T12.
IMPRESIÓN DIAGNÓSTICA: Áreas de vidrio esmerilado en lóbulos inferiores, inespecíficas, pueden ser origen inflamatorio o traducir enfermedad pulmonar intersticial inicial. Dilatación de la aurícula izquierda. Leve ateromatosis aórtica.